TC DE TÓRAX
DESCRIPCIÓN DE HALLAZGOS: Árbol traqueo-bronquial principal permeable. Algunas secreciones a nivel del bronquio fuente derecho. Pequeños nódulos centrolobulillares en los ápices pulmonares, mayor a derecha. Múltiples nódulos percisurales de morfología poligonal, de aspecto de linfonodos. Nódulo pulmonar sólido de 7 mm, con bordes lisos, en el segmento antero-medial basal del lóbulo inferior izquierdo (serie 1, imagen 212) nódulo irregular mal delimitado en el LII de 5 mm (serie 1, imagen 132) Superficies pleurales sin alteraciones, sin derrame. Corazón de tamaño normal, pericardio fino. Grandes vasos mediastínicos de trayecto y calibre conservados. Ateromatosis cálcica aortocoronaria. No se observa imágenes de condensación. Linfonodos mediastínicos de hasta 9 mm a nivel paratraqueal superior derecha. No se observa adenopatías Esqueleto torácico sin lesiones traumáticas ni infiltrativas. Pequeña hernia de bochdalek izquierda, de contenido adiposo no complicada. Múltiples imágenes calcificadas en el bazo sugerentes de granulomas.
IMPRESIÓN: Nódulos pulmonares de aspecto indeterminado. Calcificaciones aórticas y coronarias. No se demostró evidencia de fibrosis pulmonar actual.